TOMOGRAFÍA COMPUTADA DE TÓRAX

HALLAZGOS:
Árbol tráqueo-bronquial principal permeable. No se observa imágenes de condensación ni nódulos sólidos mayores de 4 mm. Pequeño nódulo en vidrio esmerilado a 5 mm en el segmento anterior del lóbulo superior izquierdo (imagen 27). Superficies pleurales y pericardio sin alteraciones. Calcificaciones a nivel valvular aórtico, del ostium coronario izquierdo y ateromatosis cálcica aórtica. Grandes vasos mediastínicos de trayecto y calibre normal. No se observa linfonodos mediastínicos aumentados de tamaño. Se identifica puente óseo entre arco anterior de la primera costilla y arco anterior de la segunda costilla, que impronta del parénquima pulmonar del segmento apical del lóbulo superior derecho y se corresponde con la imagen nodular descrita en radiografía previa. Resto de esqueleto torácico sin lesiones traumáticas ni destructiva.

IMPRESIÓN DIAGNÓSTICA:
Puente óseo entre la primera y segunda costillas derechas. Ateromatosis cálcica aórto-coronaria.